TC de tórax

Descripción de hallazgos:
Árbol traqueo-bronquial principal permeable. Sin imágenes de condensación. Nódulo de 2 mm en el segmento superior del LID, sin cambios (imagen 193, serie 1). No se observa aparición de nuevos nódulos. Leve enfisema centrolobulillar. Superficies pleurales y pericardio sin alteraciones. Corazón de tamaño normal. Grandes vasos mediastínicos de calibre y trayecto normales. Placas ateromatosas en aorta, algunas de ellas calcificadas. Adenopatía hiliar izquierda de 19 mm (en examen previo media 8 mm). No se observan lesiones óseas traumáticas ni infiltrativas. Espondilosis dorsal. Nódulo ovalado con densidad del tejido adiposo de 26 mm en la pared torácica derecha adyacente al vértice de la escápula, sin cambios. Reservorio de quimioterapia en hemitórax superior izquierdo, con catéter con extremo distal en vena cava superior.

Impresión:
Aumento de tamaño de adenopatía hiliar izquierda. Nódulo pulmonar estable . Leve enfisema pulmonar, ateromatosis aórtica, y lesión de estirpe lipomatosa escapular derecha, sin cambios.